TC DE TÓRAX

Antecedentes clínicos de Ca renal derecho, control. Se dispone tomografía computada del 25 de septiembre de 2018 para comparar. Hallazgos. Tráquea y bronquios de calibre normal, permeables. Persiste enfisema pulmonar sin variación. Extenso patrón micronodular perilinfático conocido, con caracteres de silicosis, confluente en lóbulo superior derecho, que no ha variado respecto del control previo. No se han agregado nuevas lesiones nodulares pulmonares. No hay evidencias de derrame pleural. Corazón de tamaño normal. Arteria pulmonar de calibre normal. Aorta de calibre normal, con ateromatosis, sin cambios. Persisten linfonodos parcialmente calcificados en mediastino y en hilios pulmonares, sin variación de tamaño. No se han agregado adenopatías. No se identifica lesiones óseas destructivas. Tornillo en cabeza humeral izquierda.

IMPRESIÓN:
Examen sin evidencia diseminación neoplásica al tórax. No hay variaciones significativas respecto del control previo